Informe de TC de tórax
Hallazgos: Cánula de traqueostomía bien posicionada. Tráquea y bronquios principales permeables, presencia de secreciones adosadas y ocupando parcialmente la luz de ambos bronquios principales. Impactación mucosa en bronquios segmentarios y distales del lóbulo inferior izquierdo. Pulmones poco insuflados con numerosas opacidades centro lobulillares en árbol en brote en lóbulo inferior derecho lóbulo medio, condensación con componente atelectásico del lóbulo inferior izquierdo. Derrame pleural bilateral, mayor a izquierda, donde es de moderada cuantía. Corazón de tamaño conservado. Aorta torácica presenta una dilatación del segmento ascendente, el que alcanza los 40 mm., ateroma mixto del arco y aorta descendente la que es tortuosa. Arteria pulmonar permeable. No observo adenopatías mediastínicas. Pericardio levemente engrosado.
Impresión: Derrame pleural bilateral. Hallazgos a nivel pulmonar plantean fenómenos de aspiración, con impactación mucosa en bronquios segmentarios y distales. Condensación atelectásica del lóbulo inferior izquierdo. Ateromatosis aórtica.